Antecedentes clínicos de Ca de recto, tratamiento con quimioterapia y cirugía, evaluar respuesta a tratamiento. Se dispone de tomografía computada del 26 de junio del 2018 para comparar. Hallazgos. Tráquea y bronquios de calibre normal, permeables. Persisten sin cambios los pequeños nódulos pulmonares bilaterales, los de mayor tamaño en el pulmón izquierdo de hasta 6 mm en la língula. No se han agregado nuevas lesiones nodulares pulmonares ni áreas de condensación. Opacidades reticulares y en vidrio esmerilado subpleurales en los lóbulos inferiores, de mayor magnitud que en examen previo. No hay evidencias de derrame pleural. Corazón de tamaño normal. Calcificación del anillo mitral. No se observa derrame pericárdico. Leve dilatación de la raíz aórtica y aorta ascendente hasta 41 mm. Placas de ateroma parcialmente calcificadas aórticas, en la aorta descendente de predominio hipodenso, algunas de superficie ulcerada. Dilatación del tronco arteria pulmonar, mide 34 mm. Catéter de quimioterapia con extremo distal en vena cava superior. No se han agregado adenopatías en mediastino. No se han agregado lesiones óseas destructivas.
Impresión: Pequeños nódulos pulmonares bilaterales de naturaleza indeterminada, estables. Aparición de retículo y vidrio esmerilado subpleural bibasal, que puede corresponder a enfermedad intersticial secundaria a drogas. Dilatación del tronco de la arteria pulmonar, raíz aórtica y aorta ascendente. Ateromatosis aórtica.